Descripción de hallazgos:
Vía aérea principal permeable. No se observa focos de condensación. Moderado enfisema de predominio paraseptal bilateral, asociado a tenue vidrio esmerilado periférico, especialmente en los lóbulos superiores, este último de menor cuantía que en examen previo. No se observa nódulos pulmonares sospechosos. Pequeños nódulos de 2 mm en el segmento apical del lóbulo superior derecho (2). Derrame pleural laminar izquierdo. Grandes vasos mediastínicos de calibre conservado. Corazón de tamaño normal. Calcificaciones coronarias. Engrosamiento difuso del pericardio, sin derrame significativo. Linfonodos mediastínicos de menor tamaño en examen previo, el mayor es de ubicación paratraqueal inferior derecha de 14 mm. Pequeña hernia diafragmática posterior derecha con contenido adiposo. Esqueleto torácico sin lesiones destructivas.

Impresión:
Enfisema pulmonar y vidrio esmerilado bilateral de menor cuantía, que puede traducir enfermedad pulmonar intersticial. Derrame pleural laminar izquierdo. Engrosamiento pericárdico, que puede ser residual a pericarditis previa. Ateromatosis coronaria.